TC de tórax
Descripción de hallazgos: Corazón y estructuras vasculares mediastínicas de calibre conservado. No observo adenopatías mediastínicas, hiliares, ni supraclaviculares. Superficies pleurales normales, sin derrame pleural. El campo pulmonar izquierdo exhibe una opacidad mal delimitada en vidrio esmerilado asociada a disminución de volumen que compromete el vértice y el aspecto anterior, sugerente de cambios por radioterapia, a correlacionar con antecedentes clínicos. Cambios postquirúrgicos de mastectomía izquierda. No se demostró lesiones óseas destructivas.
Impresión diagnóstica: Sin evidencia de diseminación torácica de primario conocido. Cambios postratamiento en hemitórax izquierdo.